Tomografía computada de tórax
Descripción de hallazgos: Examen técnicamente adecuado, con buena opacificación de la arteria pulmonar y sus ramas. No se observan defectos de llene en el árbol arterial pulmonar compatibles con trombos. Tronco de la arteria pulmonar de 27 mm de diámetro. Cámaras cardiacas de tamaño conservado, con relación VD/VI < 1. Grandes vasos mediastínicos sin alteraciones. Placa ateromatosa calcificada en el arco aórtico, sin cambios. Linfonodos subcarinales e hiliares bilaterales aumentados de tamaño, hasta 21 mm subcarinal, mayor que en estudio previo. Derrame pleural derecho laminar. Pericardio sin alteraciones. Múltiples masas y nódulos pulmonares, que han aumentado en número y tamaño respecto a examen previo, algunos cavitados, que tienden a confluir, el mayor de hasta 42 mm en el segmento anterior del lóbulo superior izquierdo. Tráquea y bronquios principales permeables. A nivel del bronquio lobar inferior derecho se observa compromiso endoluminal parcial por un nódulo, y amputación del bronquio segmentario basal posterior derecho e izquierdo por nódulos. Reservorio de quimioterapia en pared toráxica derecha con extremo distal en vena cava superior. Esqueleto torácico sin lesiones traumáticas ni infiltrativas evidentes.
Impresión: Examen sin evidencias de tromboembolismo pulmonar. Multiples nodulos pulmonares bialterales, en mayor numero y de mayor tamaño que en examen previo compatibles con implantes secundarios, con compromiso del bronquio lobar inferior derecho y bronquios segmentarios basales posteriores bilaterales. Adenopatías mediastínicas e hiliares bilaterales, no presentes en examen previo. Mínimo derrame pleural derecho.